TOMOGRAFÍA COMPUTADA DE TÓRAX
HALLAZGOS: Examen con adecuada opacificación de la arteria pulmonar y sus ramas. No se observan defectos de llene el árbol arterial pulmonar compatibles con trombos. Tronco de la arteria pulmonar dilatada, mide de 33 mm de diámetro. Aumento de tamaño de las cavidades izquierdas, con relación VD/VI < 1. Dilatación aneurismática de la aorta ascendente en que mide hasta 50 mm de diámetro asociado a elongación y placas calcificadas parietales de la aorta torácica. Ateromatosis de arterias coronarias y vasos supraaórticos, estos últimos impresionan elongados. Adenopatía paratraqueal inferior derecha de 16 mm de diámetro menor. No observo otras linfonodos aumentado de tamaño en el mediastino. Derrame pleural bilateral de mayor cuantía a derecha asociado a atelectasias pasivas. Árbol traqueobronquial principal permeable, con algunas áreas de contenido mucoso traqueal. Pulmones hipoinsuflados. No observo imágenes de condensación ni nódulos mayores de 4 mm. Marcapasos pectoral derecho con electrodo cuyo extremo distal se encuentra en ventrículo derecho. Fractura compresiva del cuerpo vertebral D9 y L2. Lesión hiperdensa de bordes mal definidos en la cabeza humeral derecha, que impresiona de matriz condroide, sin compromiso de la cortical adyacente, que mide 23 x 24 mm, de aspecto indeterminado. En el último corte superior se observa en la cabeza humeral izquierda una lesión de aspecto lítico de bordes bien definidos y centro hiperdenso, de aspecto no agresivo. Incidentalmente se observa imagen quística renal izquierda de 41 mm.
IMPRESIÓN: Examen sin evidencia de tromboembolismo pulmonar. Dilatación del tronco de la arteria pulmonar sugerente de hipertensión pulmonar. Cardiomegalia a expensas de las cavidades izquierdas. Dilatación aneurismática de la aorta ascendente y ateromatosis de la aorta torácica, arterias coronarias y vasos supraaórticos. Derrame pleural bilateral de mayor cuantía a derecha y atelectasias pasivas. Adenopatía mediastínica inespecífica. Fractura compresiva del cuerpo vertebral D9 y L2. Lesión de matriz condroide humeral derecha, de naturaleza indeterminada.